Hallazgos:
Árbol tráqueo-bronquial principal permeable. Cambios post quirúrgicos en lóbulo superior derecho, con suturas pulmonares en región apical e hiperdensidad pleural parietal posiblemente por pleurodesis, sin cambios. Catéter de drenaje tipo pigtail en espacio pleural en relación al neumotórax. Significativa menor de cuantía del neumotórax derecho, actualmente de leve a moderado y de ubicación basal. Reexpansión casi completa del lóbulo superior derecho y parcial del lóbulo medio y lóbulo inferior derecho. Leve derrame pleural derecho. Persisten sin cambios significativos las numerosas lesiones quísticas de forma y tamaño variables, con predominio en lóbulos superiores. No se observan lesiones nodulares sólidas de aspecto sospechoso. Pericardio sin alteraciones. Corazón de tamaño normal. Grandes vasos mediastínicos de trayecto y calibre normal. No observo linfonodos mediastínicos mayores a 10 mm. Esqueleto torácico sin lesiones traumáticas ni destructivas.

Impresión:
Leve a moderado hidroneumotórax derecho de menor cuantía, con pigtail pleural situ. Enfermedad pulmonar quística sugerente de Histiocitosis de células Langerhans, sin cambios significativos. Resto del estudio sin cambios.